Informe de TC de tórax

Hallazgos:
Examen técnicamente adecuado, con buena opacificación de la arteria pulmonar y sus ramas. No se observan defectos de llene en el árbol arterial pulmonar compatibles con trombos. En particular ya no se observan los defecto de llene compatible en rama segmentaria del LID visualizado en examen previo. Tronco de la arteria pulmonar de 24 mm de diámetro. Relación VD/VI menor a 1. Ambos valores en rango normal. Grandes vasos mediastínicos de calibre normal. Se observa placa de ateroma calcificado en arco aórtico. No se observan linfonodos mediastínicos aumentados de tamaño. Corazón de tamaño normal. Superficies pleurales y pericardio sin alteraciones. Árbol traqueo-bronquial principal permeable. Pulmones bien insuflados, sin imágenes de condensación. Pequeño nódulo subpleural calcificado a nivel del segmento superior del LII. Pequeñas bandas de aspecto atelectásico subsegmentarias basales bilaterales.

Impresión:
Examen sin evidencias de tromboembolismo pulmonar.